TC de tórax
Hallazgos: Se logra adecuado contraste a nivel de arteria pulmonar y ramas segmentarias. No se observan defectos de llene sugerentes de trombos. Arteria pulmonar a nivel de la bifurcación de calibre normal, mide 24 mm. Aorta ascendente mide 30 mm, y aorta descendente en 24 mm. Cámaras cardiacas de tamaño normal, sin desviación de septo y con relación VD/VI menor a 1. Árbol tráqueo-bronquial principal permeable. Grandes vasos mediastínicos de trayecto y calibre normal. Enfisema centrolobulillar y paraseptal, de predominio en lóbulos superiores, con bulas apicales grandes que ocupan el tercio superior de ambos pulmones. No se observa derrame pleural. No se observa linfonodos mediastínicos aumentados de tamaño. Electrodos marcapasos tricameral. Fracturas costales antiguas.
Impresión diagnóstica: Examen negativo para tromboembolismo pulmonar. Enfisema centrolobulillar y paraseptal con bulas predominantes en los lóbulos superiores.